TC DE TÓRAX

DESCRIPCIÓN DE HALLAZGOS:
Árbol traqueobronquial principal permeable, con algunas secreciones. Enfisema centrolobulillar y paraseptal de predominio en segmentos superiores. Retículo subpleural de predominio en lóbulos superiores y segmentos basales, mayor a izquierda y en regiones posteriores, asociado algunas bronquiolectasias por tracción y escaso panal. Nódulos sólidos en el segmento apicoposterior del lóbulo superior izquierdo (imágenes 136, 156, 157, 159), el mayor de ellos (imagen 143) subpleural, de 14 mm y bordes lobulados. Adenopatías hiliares izquierdas de hasta 20 mm. Pequeño nódulo sólido de 2 mm en el segmento basal medial del lóbulo inferior derecho (imagen 185). Algunos nódulos periféricos calcificados. Superficies pleurales y pericardio sin alteraciones. Cavidades cardíacas de tamaño normal. Grandes vasos mediastínicos de trayecto y calibre normal. El tronco de la arteria pulmonar mide 27 mm. Origen común para la arteria braquiocefálica derecha y carótida común izquierda. Ateromatosis aórtica de no calcificada. Esqueleto visible sin lesiones de aspecto agresivo.

IMPRESIÓN DIAGNÓSTICA:
Nódulos pulmonares solidos en el LSI, el mayor sospechoso de lesión neoplásica. Adenopatías hiliares izquierdas. Enfisema pulmonar leve. Enfermedad difusa pulmonar fibrosante con patrón probable UIP Ateromatosis aórtica no calcificada.